TC de tórax
Hallazgos: Árbol tráqueo-bronquial principal derecho permeable. Impactación mucosa ocupando el bronquio lobar inferior izquierdo, atelectasia de los segmentos superiores del LII. Grandes vasos mediastínicos de trayecto y calibre normal. Nodulos calcificados bilaterales, de hasta 3mm. No se observa derrame pleural. No se observa linfonodos mediastínicos aumentados de tamaño. Linfonodos mediastinicos calcificados en torno al bronquio del lóbulo medio, que presenta estenosis y atrapamiento aéreo a distal. Corazón de tamaño normal. Calcificaciones parietales aorticas. Lesión lítica del 5to. Arco costal derecho. Con componente de partes blandas. Gran hernia hiatal, a traves de un defecto de aproximadamente 6 cm, mide 12 cm. Y contiene colon trasverso y al estomago, el cual presenta rotación mesenterio axial, sin dilatación ni isquemia parietal.
Impresión: Gran hernia hiatal. Impactación mucosa del bronquio lobar del LII. Atelectasia de segmentos superiores Lesión lítica costal de aspecto sospechoso de malignidad.